Tomografía computada de tórax
Hallazgos: Examen técnicamente adecuado, con buena opacificación de la arteria pulmonar y sus ramas. Defectos de llene central con dilatación de las siguientes ramas de la arteria pulmonar · Del lóbulo superior, con compromiso proximal de las tres ramas segmentarias. · Del lóbulo medio y ramas segmentarias. · Porción distal de la rama para el lóbulo inferior y ramas para el segmento superior de este lóbulo y todas las ramas segmentarias basales en su porción proximal. · Ramas subsegmentarias de la língula y basales lateral y posterior del lóbulo inferior izquierdo. Tronco de la arteria pulmonar de 27 mm de diámetro. Cámaras cardiacas de tamaño conservado, con relación VD/VI mayor a 1. Aorta de calibre normal. Arterias bronquiales levemente prominentes, mayor a derecha. No se observan linfonodos mediastínicos aumentados de tamaño. No se observa derrame pleural ni pericárdico. Árbol traqueo-bronquial principal permeable. Pulmones adecuadamente insuflados, sin imágenes de condensación ni nódulos. No se observa neumotórax.
Impresión diagnóstica: Tromboembolismo pulmonar de aspecto agudo en ramas segmentarias derechas y subsegmentarias izquierdas, sin evidencia imagenológica de hipertensión pulmonar, con algunos signos de sobrecarga ventricular derecha.